Hallazgos: Examen técnicamente adecuado, con buena opacificación de la arteria pulmonar y sus ramas. Defectos de llene en la arteria pulmonar para el segmento basal posterior del lóbulo inferior derecho y en la del segmento medial del lóbulo medio, compatibles con trombos. Tronco de la arteria pulmonar de 34 mm de diámetro. Cámaras cardiacas de tamaño conservado, con relación VD/VI < 1. Grandes vasos mediastínicos sin alteraciones. Catéter venoso central con extremo distal en vena cava superior. Ateromatosis aórtica, coronaria y de vasos supraaórticos. No se observan linfonodos mediastínicos aumentados de tamaño. Superficies pleurales y pericardio sin alteraciones. Mínimo derrame pleural bilateral. Árbol traqueo-bronquial principal permeable. Atelectasias parciales de los segmentos basales laterales y posteriores de ambos lóbulos inferiores. Tubo pleural con extremo distal en la cavidad pleural adyacente la cisura menor. Sonda enteral con extremo distal en estómago. Tubo traqueal con extremo distal a 19 mm de la carina. Leve enfisema de partes blandas en la pared costal derecha.
Impresión: Tromboembolismo pulmonar basal posterior del lóbulo inferior derecho y del segmento medial del lóbulo medio. Signos de hipertensión pulmonar. Ateromatosis aórtica y coronaria de vasos supraaórticos. Atelectasias parciales de segmentos basales de ambos lóbulos inferiores. Mínimo derrame pleural bilateral.